Informe de TC de tórax
Hallazgos: Árbol tráqueo-bronquial principal permeable. Como variante anatómica, el bronquio lobar superior derecho nace de la base del bronquio fuente derecho. Compromiso pulmonar difuso caracterizado por opacidades en vidrio esmerilado parcheadas bilaterales, de distribución periférica y peribroncovascular, sin gradiente ápico-basal, asociado a algunas bandas parenquimatosas bibasales. No se observa panalización ni focos de condensación. Pequeño nódulo de 5 mm en la língula. No se observa nódulos sospechosos. No se observa derrame pleural ni pericárdico. Corazón de tamaño normal. Grandes vasos mediastínicos de trayecto y calibre conservados. No se observa linfonodos mediastínicos aumentados de tamaño. Linfonodo hiliar derecho de 6 mm. Esqueleto torácico sin lesiones traumáticas ni infiltrativas evidentes.
Impresión: Enfermedad pulmonar difusa caracterizada por vidrio esmerilado. Considerar entre los diagnósticos diferenciales neumonía viral y neumonitis por hipersensibilidad. Se sugiere controlar.